TOMOGRAFÍA COMPUTADA DE TÓRAX
DESCRIPCIÓN DE HALLAZGOS: Árbol tráqueo-bronquial principal permeable. Neumotórax derecho de severa cuantía que determina colapso casi completo del lóbulo inferior y parcial del lóbulo superior, sin comprometer el segmento posterior del lóbulo superior derecho. además se observan leve desviación del mediastino a izquierda. Persisten las numerosas imágenes quísticas de forma y tamaño variable, bilaterales de predominio en lóbulos superiores, sin cambios significativos. Imágenes espontáneamente hiperdensas en ambas superficies pleurales, posiblemente material de pleurodesis. Nódulo sólido en el segmento ápico-posterior del lóbulo superior izquierdo, de 4 mm (imagen 152). Pericardio sin alteraciones. Corazón de tamaño normal. Grandes vasos mediastínicos de trayecto y calibre normal. El tronco de la arteria pulmonar mide 27 mm. No observo linfonodos mediastínicos mayores a 10 mm. Esqueleto torácico sin lesiones traumáticas ni destructivas.
IMPRESIÓN DIAGNÓSTICA: Neumotórax a tensión derecho. Enfermedad quística pulmonar, probablemente corresponda a Histiocitosis de células de Langerhans, sin cambios significativos. Nódulo pulmonar de carácter inespecífico, sin cambios. Se notifica a Dra. [NOMBRE] a las 23:50 hrs.